Tomografía computada de tórax

Descripción de hallazgos:
Árbol traqueo-bronquial principal permeable. Pulmones adecuadamente insuflados, con atelectasias pasivas de ambos lóbulos inferiores. Pequeños nódulos poligonales paracisural derecho y en segmento anterior del LSD, de aspecto no agresivo. Leve derrame pleural bilateral, mayor a izquierda. Corazón de tamaño normal. Pericardio sin alteraciones. Grandes vasos mediastínicos de trayecto y calibre normales. No se observan linfonodos mediastínicos aumentados de tamaño. Leve enfisema y aumento de densidad de las partes blandas del cuello infra hioideo, que se extiende a tejido adiposo del mediastino superior, en contexto postquirúrgico, sin colecciones evidentes. Tubo de drenaje cervical en relación al lecho quirúrgico. Esqueleto torácico sin lesiones traumáticas ni infiltrativas evidentes.

Impresión:
Leve derrame pleural bilateral, mayor a izquierda, asociado a atelectasias pasivas de ambos lóbulos inferiores. Cambios de aspecto postquirúrgico en cuello y mediastino superior, sin colecciones.